Informe de TC de tórax
Descripción de hallazgos: Adecuado contraste la arteria pulmonar. Extenso defecto de llene y dilatación del tronco de la arteria pulmonar izquierda, con extensión a sus ramas segmentarias, compatibles con trombos. No se observan trombos de las ramas arteriales derechas Arteria pulmonar a nivel de la bifurcación de calibre normal. Cámaras cardiacas de tamaño normal, sin desviación de septo y con relación VD/VI menor a 1. No se observa derrame pericárdico. Grandes vasos mediastínicos de calibre y trayecto normales. No se observan adenopatías mediastínicas. Árbol traqueo-bronquial principal permeable. Foco de condensación subpleural en el segmento anteromedial del lóbulo inferior derecho, asociado a imágenes en vidrio esmerilado de todo los segmentos basales del mismo lóbulo, no presente en estudio previo. Ha aparecido un nódulo sólido redondeado de 15 x 18 mm en relación al aspecto inferior de la cisura mayor derecha. Atelectasias subsegmentaria en segmento lateral del lóbulo medio. No se observa derrame pleural. No se observan lesiones óseas traumáticas ni destructivas.
Impresión: Extenso tromboembolismo pulmonar agudo izquierdo, sin signos de sobrecarga ventricular derecha. Foco de condensación a imágenes en vidrio esmerilado del lóbulo inferior izquierdo que pueden corresponder a áreas de infarto - Hemorragia pulmonar. Nódulo pulmonar derecho, no presente en estudio previo.